DESCRIPCIÓN DE HALLAZGOS: Se obtiene contraste adecuado de la arteria pulmonar hasta nivel segmentario. Defecto lineal en rama segmentaria del lóbulo superior derecho, compatible con residuo de trombo antiguo (visible en tomografía computada previa del año 2012). Tronco de la arteria pulmonar de calibre normal. Cámaras cardíaca de tamaño normal. Pericardio fino. No se observa foco de condensación. Nódulos pulmonares a derecha sin cambios con respecto tomografía computada previa del año 2012 .
IMPRESIÓN: Trombo residual en rama segmentaria del LSD. Pequeños nódulos pulmonares, estables en mas de dos años de control (criterio de benignidad).